TC DE TÓRAX
DESCRIPCIÓN DE HALLAZGOS: Examen limitado por presencia de artefactos de movimiento respiratorio e hipoinsuflación. Árbol tráqueo bronquial principal permeable. Derrame pleural bilateral de moderada cuantía, algo mayor a derecha, con componente cisural y adherencia a izquierda. Esto se acompaña de atelectasia pasiva de las porciones posteriores y basales de ambos pulmones. Catéter percutáneo multi propósito con extremo en la cavidad pleural izquierda hacia su aspecto basal. Parénquima pulmonar sin imágenes de condensación ni nódulos de aspecto sospechoso. Engrosamiento difuso de septos interlobulillares. Discreto septal hacia ambas bases pulmones. Corazón levemente aumentado de tamaño, con crecimiento de ambas aurículas. Derrame pericárdico laminar. Calcificación de la porción inferior del anillo valvular mitral. Grandes vasos mediastínicos de trayecto y calibre conservados. Placas ateromatosas calcificadas aórticas y de sus ramas coronarias y troncos supraaórticos. Linfonodos mediastínicos paratraqueales izquierdos de hasta 8 mm. Pequeño nódulo hipodenso de 7 mm. en el lóbulo tiroídeo izquierdo. Secuela de fractura costal del arco posterior de la quinta costilla derecha. Como variante hay una costilla cervical derecha.
IMPRESIÓN: Derrame pleural bilateral, mayor a derecha. Signos de edema pulmonar. Cardiomegalia, mínimo derrame pericárdico. Ateromatosis cálcica aorto-coronaria. Nódulo tiroídeo izquierdo.